Tomografía computada de tórax
Hallazgos: Examen poco inspirado y con artefacto de movimiento. Árbol traqueo-bronquial principal permeable, con algunas calcificaciones paretales. Han aumentado las opacidades en vidrio esperilado bilaterales de predominio periférico y basal. Han aparecido focos de condensación en língula y en los segmentos basales posteriores de ambos lóbulos inferiores Enfisema paraseptal y centrolobulillar sin cambios. Múltiples calcificaciones dentritiformes en lóbulos inferiores mayor a derecha. Ha aparecido leve derrame pleural bilateral. Corazón de tamaño normal. Superficie pericárdica sin alteraciones Grandes vasos mediastínicos de trayecto y calibre conservados. Ateromatosis calcificadas aórtocoronaria y de vasoss supraaórticos. Adenopatías mediastínicas paratraqueales derechas y subaórticas. Esqueleto torácico sin evidencia lesión destructiva. Nódulo tiroideo izquierdo sin variación.
Impresión: Progresión de las áreas en vidrio esmerilado bilaterales y periféricas, de predominio basal y aparición de focos de condensación en língula y lóbulos inferiores, concordante con el antecedente de neumonía viral. Leve derrame pleural bilateral. Adenopatías mediastínicas. Resto sin cambios.